TC de tórax

Hallazgos:
Adecuado contraste de la arteria pulmonar y ramas principales. Defecto de llene que compromete rama para el segmento basal anterior del lóbulo inferior derecho compatible con trombo. Arteria pulmonar mide hasta 25 mm a nivel del tronco. Cámaras cardíacas con una relación ventrículo derecho/ventrículo izquierdo mayor a 1. Aorta y tronco supraaórticos permeables, con algunas placas de ateroma calcificadas parietales. Linfonodos mediastínicos de hasta 10 mm. Vía aérea central permeable. Enfermedad pulmonar difusa, caracterizada por vidrio esmerilado, signos de fibrosis, sin panalización, con distribución periferica y central, y lobulillos de mayor transparencia. No se observa neumotórax ni derrame pleural. Imagen lítica con algunas trabéculas en su interior, de aspecto no agresivo, en el cuerpo vertebral T12. Pequeña hernia hiatal por deslizamiento.

Impresión:
Tromboembolismo pulmonar segmentario basal anterior derecho. Enfermedad pulmonar difusa sin caracteres típicos de UIP, posiblemente neumonitis por hipersensibilidad. Signos de sobrecarga ventricular derecha, posiblemente por enfermedad pulmonar difusa cronica Ateromatosis aórtica. Pequeña hernia hiatal por deslizamiento.